TC de tórax
Hallazgos: Se logra adecuada representación de tronco de arteria pulmonar y sus ramas principales hasta el nivel segmentario. Hay arterfactos de movimiento que limitan la exploración. No se identifican defectos de llene sugerentes de trombosis. El tronco de la arteria pulmonar es de calibre conservado, mide 27 mm de diámetro. La relación entre diámetro del ventrículo derecho y ventrículo izquierdo es menor a 1. Arbol traqueo bronquial principal permeable. Turo orotraqueal a 2.2 cm de la carina. Pulmones hipoinsuflados. Se observa leve derrame pleural bilateral mayor a derecha, asociado a algunos pequeños focos de relleno alveolar que impresionan atelectásicos. Hay focos no relacionados con el derrame en segmentos posteriores Se observa atenuación en vidrio esmerilado difuso bilateral en mosaico, que puede estar en el contexto de un distress respiratorio. No se observa neumotórax. Linfonodos mediastínicos de tamaño conservado. Corazón de tamaño conservado. Aorta permeable de calibre conservado. Sonda en esófago, con extremo distal en estómago.
Impresión: Examen sin evidencias de tromboembolismo pulmonar. Derrame pleural bilateral leve mayor a derecha. Algunos focos de relleno alveolar y el vidrio esmerilado difuso bilateral, que puede estar en el contexto infeccioso o un distress respiratorio.